Tomografía computada de tórax

Hallazgos:
Se obtuvo adecuada representación del territorio vertebral pulmonar demostrando que el tronco de la arteria pulmonar es de calibre normal (1,9 cm), y permeable, al igual que sus ramas intrapulmonares evaluables hasta el nivel subsegmentario, tampoco se observa ramas de pared engrosada, estenóticas ni obstruidas. La aorta torácica es de calibre normal, y no se verifica dilatación de arterias bronquiales. El corazón es de tamaño normal, existe una leve dilatación del ventrículo derecho que alcanza 4,5 cm y la relación del diámetro entre el ventrículo y el ventrículo izquierdo es cercana a uno. No hay derrame pleural ni pericárdico. Hay algunos linfonodos mediastínicos en la región aortopulmonar y paratraqueal inferior, que no alcanzan 10 mm de diámetro. Hay mínimo reflujo de contraste hacia las venas hepáticas. En el parénquima pulmonar no observo evidencias de infarto pulmonar, ni atenuación en mosaico, tampoco otras alteraciones.

Impresión diagnóstica:
Sin evidencias de tromboembolismo pulmonar. Leve dilatación del ventrículo derecho que puede estar en el contexto de sobrecarga.